Informe de TC de tórax
Hallazgos: Examen técnicamente adecuado, con buena opacificación de la arteria pulmonar y sus ramas. No se observa defectos de llenado sugerentes de trombos. Tronco de la arteria pulmonar mide 21 mm. Aorta torácica de calibre normal. Cámaras cardíacas de tamaño normal, con relación ventricular conservada. Pericardio fino. No se observa adenopatías mediastínicas. Superficies pleurales sin alteraciones. Vía aérea principal permeable. No se observa focos de condensación ni nódulosos sospechoso. Disminución de la densidad hepática. Lesión hipodensa de 9 mm en LHD. No se observa riñón derecho. Esqueleto torácico sin lesiones de aspecto agresivo.
Impresión: Sin evidencia de tromboembolismo pulmonar. Esteatosis y pequeña lesión focal hepática, indeterminada.